TOMOGRAFÍA COMPUTADA DE TÓRAX
DESCRIPCIÓN DE HALLAZGOS: Vía aérea tráqueo-bronquial permeable. Se observa múltiples opacidades centrolobulillares y en árbol en brote bilateral, asociado a algunos focos de relleno alveolar más confluentes en el lóbulo inferior izquierdo. Superficies pleurales lisas. Corazón de tamaño normal. Pericardio sin alteraciones. Grandes vasos mediastínicos de calibre conservado. El tronco de la arteria pulmonar mide 29 mm. Se observa linfonodos mediastínicos aumentados de tamaño, ubicados en región subaórtica y paracardíaca anterior, que miden hasta 10 mm. Placas de ateroma calcificadas en aorta torácica y ramas supraaórticas, como también en la válvula aórtica y arteria descendente anterior. Esqueleto óseo sin alteraciones.
IMPRESIÓN DIAGNÓSTICA: Hallazgos compatibles con extensa bronquiolitis infecciosa. Adenopatías mediastínicas posiblemente reactivas,